Informe de TC de tórax
Hallazgos: Traqueostomía. Vía aérea principal permeable con algunas secreciones traqueales. Ha disminuido significativamente el compromiso pulmonar descrito previamente, persisten focos de condensación periféricos y peribroncovasculares en el pulmón derecho y el resto del compromiso es fundamentalmente vidrio esmerilado, con leve engrosamiento septal en el lóbulo superior derecho. Grandes vasos mediastínicos permeables y de calibre conservado. Corazón de tamaño normal. No se observa derrame pericárdico. Pequeña adenopatía retrotraqueal de 8 mm e hiliares derechas, sin cambios. Catéter yugular derecho con extremo distal en aurícula derecha. Sonda enteral avanzada abdomen. Leve derrame pleural derecho. Fracturas de arco costales anteriores, con signos de consolidación en evolución.
Impresión diagnóstica: Disminución del compromiso alveolar bilateral. Leve derrame pleural derecho.